TC de tórax

Hallazgos:
Examen técnicamente adecuado, con buena opacificación de la arteria pulmonar y sus ramas. No se observan defectos de llene en el árbol arterial pulmonar compatibles con trombos. Tronco de la arteria pulmonar de 24 mm de diámetro. Cámaras cardiacas aumentadas de tamaño, con relación VD/VI < 1. Ateromatosis cálcica de arterias coronarias y anillo de la válvula mitral. Aorta torácica de calibre y trayecto normales. Ateromatosis cálcica de aorta y troncos supra-aorticos, destacando la presencia de una placa de ateroma mixto a nivel del tercio proximal de la arteria subclavia izquierda que determina una estenosis de aproximadamente un 50%. Numerosas adenopatías mediastínicas a nivel paratraqueal superior e inferior a derecha, paratraqueales izquierdas, pre-vasculares, subcarinales, de hasta 23 mm. Adenopatias hiliares bilaterales. Derrame pleural bilateral de moderada cuantía a izquierda y leve a derecha. Pericardio sin alteraciones. Árbol traqueo-bronquial principal permeable. Extensos focos de condensación bilaterales, de distribución predominantemente peribroncovasculares asociado a algunas opacidades parchadas en vidrio esmerilado. Fracturas costales a izquierda de aspecto antiguo.

Impresión diagnóstica:
Examen sin evidencias de tromboembolismo pulmonar. Extensos focos de condensación pulmonar bilateral Adenopatias mediastínicas e hiliares bilaterales. Ateromatosis aorto-coronaria. Placa de ateroma mixto a nivel de la arteria subclavia izquierda que determina una estenosis significativa. Derrame pleural bilateral.